INFORME DE TC DE TÓRAX

HALLAZGOS:
Tubo de traqueostomía ingresando en tercio proximal de tráquea con extremo distal a 79 mm. de la carina. Traquea con morfología en “vaina de sable”. Marcado engrosamiento hasta 8 mm. de los tercios proximal y medio de la tráquea con algunas calcificaciones gruesas en su pared que disminuyen el calibre hasta 1 cm2 en la región más estrecha. Engrosamiento bronquial bilateral. Pulmones con extensas áreas de enfisema centrolobulillar de predominio en lóbulos superiores, mayor a izquierda, sin cambios significativos con respecto a estudio previo. Algunas atelectasias subsegmentarias en ambos lóbulos superiores. Atelectasia del lóbulo medio. Nódulo en vidrio esmerilado (subsólido) de 5 mm. en periferia del segmento basal lateral derecho (Im 143), sin cambios desde el año 2010. Pleuras y pericardio sin alteraciones. Esófago se observa dilatado en todo su trayecto, puede estar en contexto de un trastorno motor. Pequeña hernia hiatal por deslizamiento. Corazón de tamaño normal. Grandes vasos mediastínicos de calibre conservado. Aorta y coronarias con algunas placas de ateroma calcificadas en su pared. Se observa calcificación valvular aórtica. No se observan linfonodos mediastínicos mayores de 10 mm.

IMPRESIÓN:
Moderado engrosamiento traqueal y estenosis moderada-severa. Enfisema pulmonar. Ateromatosis cálcica aorto-coronaria. Dilatación de esófago toráxico que puede estar en contexto de trastorno motor. Pequeña hernia hiatal por deslizamiento.